Informe de TC de tórax
Hallazgos: Tráquea permeable, con escasas secreciones. Tubo traqueal a 50 mm de la carina. Atelectasias parcial del LID y completa del LII. Opacidad nodular en vidrio esmerilado de 5 mm en el segmento lingular (imagen 340, serie 1) Moderado derrame pleural bilateral mayor a izquierda. Superficie pericárdica sin alteraciones. Corazón de tamaño normal. Grandes vasos mediastínicos de calibre y trayecto normales. Placas ateromatosas calcificadas en aorta y arterias coronarias. No se observa linfonodos mediastínicos aumentados de tamaño. Esqueleto torácico sin lesiones destructivas ni infiltrativas evidentes. Catéter venoso derecho con extremo distal en vena cava superior. Sondas enterales avanzadas a abdomen.
Impresión diagnóstica: Moderado derrame pleural bilateral mayor a izquierda. Atelectasia completa del LII y parcial del lóbulo inferior derecho. Pequeña imagen nodular en vidrio esmerilado, inespecífica. Ateromatosis aortocoronaria.